DESCRIPCIÓN DE HALLAZGOS:
Árbol traqueo-bronquial principal permeable. Como variante anatómica, el bronquio para el segmento posterior del lóbulo superior derecho nace independiente de los bronquios anterior y apical del mismo lóbulo. No se observa imágenes de condensación, derrame pleural ni nódulos pulmonares sospechosos. Corazón de tamaño normal. Pericardio sin alteraciones. Grandes vasos mediastínicos de trayecto y calibre normales. Leve ateromatosis cálcica aorto-coronaria y supraaórtica. No se observa linfonodos mediastínicos aumentados de tamaño. Adenopatías en las cadenas mamarias internas de hasta 7 mm. Secuelas de fracturas costales múltiples a derecha. Cambios degenerativos de la columna dorsolumbar, con una fractura por aplastamiento del cuerpo vertebral L1.

IMPRESIÓN:
Adenopatías en cadenas mamarias internas. Leve ateromatosis calcificada aortocoronaria. Secuelas de fractura costales a derecha y fractura por aplastamiento lumbar alta.